TC de tórax
Hallazgos: Arbol traqueo principal permeable. Nódulos pulmonares que se controlan no muestran cambios significativos. El nódulo de mayor tamaño del LSI mide 9 mm. Bandas atelectásicas de similares características que el examen anterior. No se observan imágenes de condensación. Superficie pleural y pericardio sin alteraciones. Corazón de tamaño levemente aumentado. Engrosamiento del hemidiafragma derecho, adyacente a una colección hidroaérea perihepática derecha de similares características que el examen anterior. Grandes vasos mediastínicos de calibre y trayecto conservado. Las adenopatías mediastínicas presentan aumento en su tamaño. A modo de ejemplo la adenopatía hiliar derecha que anteriormente medía 16 mm., en la actualidad mide 18 y la paratraqueal superior derecha que en anteriormente medía 18 mm. actualmente mide 21mm. No se observan lesiones óseas destructivas. Pequeño foco enostósico de la cabeza humeral izquierda.
Impresión: Nódulos pulmonares sin cambios significativos en relación al estudio anterior. Aumento de tamaño de las adenopatías mediastínicas.